TC de tórax

Hallazgos:
Árbol tráqueo-bronquial principal permeable. Grandes vasos mediastínicos de trayecto y calibre normal. Pulmones bien insuflados, compromiso pulmonar difuso periférico caracterizado por opacidad en vidrio deslustrado, bilateral y simétrico, de predominio basal, con relativo respeto subpleural. Presencia de bronquiectasias por tracción y quistes subpleurales. No se demuestra áreas de panalización categóricas, No se observa derrame pleural. No se identifican linfonodos mediastínicos aumentados de tamaño. Dilatación esofágica difusa, que compromete todo el trayecto del mismo, en el contexto de su enfermedad de base. Corazón de tamaño normal. Placa calcificada en arteria coronaria izquierda.

Impresión:
Enfermedad pulmonar difusa, el patrón es compatible con NSIP de tipo celular. Dilatacion esofágica difusa. Ateromatosis calcificada coronaria incipiente.